Tomografía computada de tórax
Hallazgos: Tráquea y bronquios principales permeables. Opacidades reticulares de predominio basal y periférico bilaterales, asociada a tenue vidrio esmerilado con disposición en mosaico, que han disminuido respecto a examen previo. No hay evidencias de panalización. Escasas bronquiectasias por tracción. Nódulos de 2 mm en el segmento posterior y apical del lóbulo superior a derecha. Nódulos calcificados de hasta 3 mm, bilaterales, benignos. No se observa derrame pleural. Grandes vasos mediastínicos de trayecto conservado, con placas de ateroma calcificadas en la aorta y troncos supraaórticos. Corazón de tamaño normal. No se identifica linfonodos mediastínicos aumentados de tamaño.
Impresión: Opacides reticulares y en vidrio esmerilado según lo descrito, compatible con enfermedad pulmonar difusa inicial. Considerar entre los diagnósticos diferenciales neumonitis por hipersensibilidad vs NSIP. Nódulos pulmonares derechos de naturaleza indeterminada. Ateromatosis cálcica de aorta y tronco supraaórtico.